Tomografía computada de tórax

Descripción de hallazgos:
Árbol traqueo-bronquial principal permeable. Trazas de enfisema centrolobulillar de predominio en los lóbulos superiores. Foco de condensación- atelectasia casi completa del lóbulo inferior derecho y del segmento lateral del lóbulo medio. Imágenes de condensación en los segmentos basal lateral y posterior del lóbulo inferior izquierdo. Imágenes en vidrio esmerilado en el segmento ápico posterior de lóbulo superior izquierdo y algunas tenues áreas también en vidrio esmerilado en segmento lingular inferior y algunos nodulillos en vidrio esmerilado con distribución árbol en brote de predominio en el lóbulo superior izquierdo. Moderado derrame pleural derecho con densidad líquida, sin signos de loculación. Pericardio sin alteraciones. Corazón de tamaño normal. Grandes vasos mediastínicos de trayecto y calibre normales. Algunas linfonodos paraaórtico aumentados de tamaño de hasta 7 mm. No se observan linfonodos mediastínicos aumentados de tamaño. Esqueleto torácico sin lesiones de aspecto agresivo. Foco de enostosis cuerpo de T9. Espondilosis dorsal.

Impresión:
Foco de condensación - Atelectasia del lóbulo inferior derecho, del segmento lateral del lóbulo medio, de lossegmentos basal lateral y posterior del lóbulo inferior izquierdo asociado a imágenes en vidrio esmerilado de predominio en el lóbulo superior izquierdo, con algunos nodulillos con distribución en árbol en brote, de probable origen inflamatorio - Infeccioso. Moderado derrame pleural derecho, sin signos de loculación. Trazas de enfisema centrolobulillar.